Tomografía computada de tórax
Hallazgos: Árbol tráqueo-bronquial principal permeable. Grandes vasos mediastínicos de trayecto y calibre normal. Nódulo pulmonar sólido de 4 mm en el segmento basal lateral del LII (imagen 197), sin cambios. No se identifican nódulos pulmonares de aspecto sospechoso. No se observa derrame pleural. No se identifican adenopatías mediastínicas. Corazón de tamaño normal. Ateromatosis calcificada aórtica, extremo proximal de la arteria subclavia derecha y en arteria coronaria izquierda Cambios degenerativos de columna dorsal. No se identifican lesiones óseas torácicas destructivas.
Impresión: Pequeño nódulo pulmonar izquierdo sin cambios.